TOMOGRAFÍA COMPUTADA DE TÓRAX
DESCRIPCIÓN DE HALLAZGOS: Árbol traqueo-bronquial principal permeable. No observo focos de condensación. Nódulos centrolobulillares, algunos con morfología en árbol en brote agrupados el LSI. Nódulos de 5 mm periférico en el segmento anterior del lóbulo superior derecho (imagen 178), de 4 mm en el segmento basal lateral del lóbulo inferior derecho (265) y de 5 mm en el segmento anterior de lóbulo superior izquierdo (161). Superficies pleurales y pericardio sin alteraciones. Corazón de tamaño normal. Grandes vasos mediastínicos de trayecto y calibre normales. El tronco de la arteria pulmonar mide 23 mm. No se observa linfonodos mediastínicos aumentados de tamaño. Esqueleto torácico sin lesiones de carácter agresivo. Nódulos hipodensos tiroideos bilaterales.
IMPRESIÓN: Nódulos centrolobulillares en LSI, de aspecto inflamatorio. Pequeños nódulos pulmonares bilaterales de naturaleza indeterminada. Nódulos tiroideos.